Tomografía computada de tórax
Descripción de hallazgos: Adecuada opacificación de la arteria pulmonar y sus ramas principales. No se observan defectos de llene en el árbol arterial pulmonar compatibles con trombos. Tronco de la arteria pulmonar de 21 mm de diámetro. Cámaras cardíacas de tamaño conservado, con relación VD/VI menor a 1. Mínima cantidad de líquido pericárdico. Leve derrame pleural izquierdo. Grandes vasos mediastínicos permeables y de calibre conservado. Linfonodos mediastínicos e hiliares izquierdos de hasta 10 mm. Árbol traqueo-bronquial principal permeable. Vía aérea central principal permeable. Diminución de volumen del campo pulmonar izquierdo, con leve ascenso del hemidiafragma y atelectasia de segmentos basales del LII y subsegmentarias del lóbulo medio y língula. No se observa focos de condensación. Engrosamiento liso septal y opacidad en vidrio esmerilado bilateral de predominio en lóbulos superiores, de aspecto congestivo. Nódulos sólidos de 7 y 3 mm en el segmento basal lateral del LID y apical de lóbulo superior derecho (imágenes 123 y 194 respectivamente). Esqueleto torácico sin lesiones destructivas evidentes.
Impresión: Examen sin evidencia de tromboembolismo pulmonar. Signos de congestión pulmonar. Mínimo líquido pericárdico y leve derrame pleural izquierdo. Ascenso hemidiafragmático izquierdo, con atelectasia parcial del lóbulo inferior. Nódulos sólidos derechos, de naturaleza indeterminada.